Informe de TC de tórax

Hallazgos:
Se compara con examen de Septiembre del 2010. Árbol tráqueo-bronquial principal permeable. Grandes vasos mediastínicos de trayecto y calibre normal. Pulmones sin imágenes de condensación. Persiste disminución del volumen en el segmento apical derecho, asociado a presencia de pequeñas bronquiectasias, sin cambios significativos con examen previo. Nódulos pulmonares bilaterales menores de 5 mm, sin cambios al comparar con estudio previo. No se observa derrame pleural. No se observa linfonodos mediastínicos aumentados de tamaño. Corazón de tamaño normal.

Impresión diagnóstica:
Nódulos pulmonares bilaterales, de naturaleza indeterminada, sin cambios. Atelectasia y bronquiectasias apicales derechas, estables.